Informe de TC de tórax

Hallazgos:
Adecuada opacificación de arterias pulmonares. Se identifican defectos intraluminales sugerentes de tromboembolismo pulmonar agudo en ramas de ambas arterias pulmonares, tanto de lóbulos inferiores como superiores. Árbol tráqueo-bronquial principal permeable. Pulmones bien insuflados, sin sombras de condensación ni nódulos. Pequeñas bandas atelectásicas bibasales subsegmentarias. No se observa derrame pleural. No se observa linfonodos mediastínicos aumentados de tamaño. Grandes vasos mediastínicos de trayecto y calibre normal. Tronco de arteria pulmonar dentro de limites normales Corazón con relación VD/VI mayor a 1. Escaso reflujo de contraste hacia venas hepáticas.

Impresión:
Tromboembolismo pulmonar agudo bilateral con signos sugerentes de sobrecarga cardiaca derecha. Pequeñas bandas atelectasias subsegmentarias bilaterales.